Informe de TC de tórax

Descripción de hallazgos:
Árbol tráqueo-bronquial principal permeable. El tronco de la arteria pulmonar mide hasta 30 mm. Vena cava persistente superior izquierda, que drena en el seno coronario. No se observa vena innominada. No se identifica focos de condensación ni nódulos pulmonares sospechosos. Banda atelectásica en el LSI. No se observa derrame pleural ni pericárdico. No se identifica adenopatías mediastínicas. Corazón de tamaño normal. Nódulo tiroideo izquierdo hipodenso de 8 mm. No se observa lesiones óseas torácicas traumáticas o destructivas.

Impresión:
Pequeño nódulo tiroideo izquierdo. Vena cava superior izquierda persistente.